Hallazgos: Árbol traqueo-bronquial principal permeable. Atelectasias subsegmentarias del segmento lateral del lóbulo medio, del segmento basal lateral y posterior del lóbulo inferior derecho, de los segmentos basales del lóbulo inferior izquierdo y lingular inferior del lóbulo superior izquierdo. No se observan imágenes de condensación ni nódulos mayores a 5 mm. No se observa derrame pleural. Corazón aumentado de tamaño. No se observa derrame pericárdico. Grandes vasos mediastínicos de trayecto y calibre normales. Ateromatosis cálcica en arco aórtico. No se observan linfonodos mediastínicos aumentado de tamaño. Fractura del cuarto y quinto arcos costales anteriores derechos, no desplazadas. Resto del esqueleto torácico sin evidencia de lesiones traumáticas evidentes.
Impresión diagnóstica: Fracturas costales derechas, no desplazadas. Atelectasia subsegmentarias bilaterales, sugerentes de hipoinsuflación.